TOMOGRAFÍA COMPUTADA DE TÓRAX
DESCRIPCIÓN DE HALLAZGOS: Árbol tráqueo bronquial principal permeable. Opacidades en vidrio esmerilado de distribución central, de predominio perihiliar y en lóbulos superiores. Engrosamiento septal y del intersticio axial. Atelectasia parcial de los lóbulos inferiores. No se observan nódulos pulmonares mayores de 4 mm. Derrame pleural bilateral moderado, con densidad de líquido. Pericardio sin alteraciones. Corazón de tamaño normal. Grandes vasos mediastínicos de trayecto y calibre normales. Algunos linfonodos cervicales inferiores, axilares y mediastínicos de hasta 10 mm. Esqueleto torácico sin lesiones destructivas. Aparente secuela de fractura del 2do arco costal anterior derecho. Imagen esclerótica en cuerpo vertebral T12, posiblemente foco de enostosis. Catéter de reservorio subclavio izquierdo con su extremo distal en vena cava superior. Pequeña hernia diafragmática posterior izquierda con contenido adiposo.
IMPRESIÓN DIAGNÓSTICA: Derrame pleural bilateral moderado asociado a atelectasia parcial de los lóbulos inferiores. Algunos signos de edema intersticial pulmonar bilateral. Las opacidades en vidrio esmerilado bilaterales pueden estar en contexto de edema o ser de origen inflamatorio.